TC de tórax

Hallazgos:
Árbol tráqueo-bronquial principal permeable. No se identifica focos de condensación. Nódulos calcificados bilaterales. Extenso enfisema centro-lobulillar, paraseptal y panlobulillar de predominio de lóbulos superiores. Atelectasias subsegmentarias bibasales. No se observa derrame pleural. Derrame pericárdico de leve cuantía. Corazón de tamaño normal. Tronco de la arteria pulmonar aumentada de calibre, de hasta 33 mm. Dilatación aneurismática de aorta descendente con un diámetro máximo de 44 mm. Extensa ateromatosis aórtica con placas complejas y trombosis parcial del lumen en la región inferior. No se identifica linfonodos mediastínicos aumentados de tamaño. Esqueleto torácico sin lesiones traumáticas ni infiltrativas evidentes.

Impresión:
Extensa ateromatosis aórtica, de troncos supra-aórticos. Aneurisma de aorta descendente con trombosis parcial y placas de ateroma complejas. Aumento de calibre de la arteria pulmonar que puede estar en contexto de hipertensión pulmonar. Leve derrame pericárdico. Enfisema pulmonar severo.